Informe de TC de tórax
Hallazgos: Árbol traqueo-bronquial principal permeable. Se identifica lóbulo ácigos como variante anatómica. Áreas parcheadas difusas de vidrio esmerilado periférico, mayor hacia las bases y hacia la izquierda. El de la periferia del LSI presenta morfología en halo reverso No se identifican imágenes de condensación Pequeño nódulo de 6 mm en el segmento basal lateral del LID. Superficies pleurales y pericardio sin alteraciones. Corazón de tamaño normal. Grandes vasos mediastínicos de trayecto y calibre normales. No se identifican linfonodos mediastínicos mayores 10 mm. Esqueleto torácico sin lesiones de aspecto agresivo. En las porciones visibles del abdomen se identifica un quiste hepático simple de 15 mm en el segmento VII y un quiste simple renal izquierdo de 48 mm.
Impresión: Focos de aumento de la densidad con distribución que asemeja una neumonía organizada, hallazgo considerado típico para neumonía COVID19. Pequeño nódulo pulmonar en el LID Quistes simples hepático y renal izquierdo.